HALLAZGOS:
Se logra adecuado contraste a nivel del tronco de la arteria pulmonar. Se observan defectos de llenado en ambas ramas principales de la arteria pulmonar y ramas segmentarias para los lóbulos inferiores, lóbulo medio, para segmentos apical y posterior del lóbulo superior derecho y para el segmento anterior del lóbulo superior izquierdo. Se observan signos de sobre carga ventricular determinado por aumento de tamaño del ventrículo derecho con una relación ventrículo derecho-ventrículo izquierdo mayor a 1, con leve desviación septal. No se observa reflujo de contraste por la vena cava inferior y suprahepáticas, ni dilatación del tronco de la arteria pulmonar, este mide 28 mm. Corazón de tamaño normal. Vasos supraaórticos y aorta de trayecto y calibre normal. No se observa derrame pericárdico. En el parénquima pulmonar se observa una opacidad parenquimatosa basal derecha con centro hipodenso heterogéneo sugerente de infarto o hemorragia. Atelectasia basal posterior izquierda. No se observan otros focos de condensación del parénquima pulmonar. Pequeño nódulo sólido de 6 mm. basal anterior derecho (imagen 223). No se observa derrame pleural. Linfonodos mediastínicos aumentados de tamaño, superiores, para-esofágicos y retrocrurales de hasta 19 mm.

IMPRESIÓN:
Tromboembolismo pulmonar bilateral central, lobar y segmentario bilateral con signos de sobrecarga ventrículo derecho. Opacidad parenquimatosa basal derecha sugerente de infarto o hemorragia. Adenopatías mediastínicas.